Informe de TC de tórax

Hallazgos:
Árbol tráqueo-bronquial principal permeable. Grandes vasos mediastínicos de trayecto y calibre normal. Cateter de quimioterapia con su extremo distal en vena cava superior. Nodulo de 3 mm en el segmento anterior del LSD. Nodulo calcificado de 3 mm en el segmento anterior del LSI de aspecto residual No se observa derrame pleural. No se observa linfonodos mediastínicos aumentados de tamaño. Corazón de tamaño normal.

Impresión diagnóstica:
Pequeño nódulo pulmonar del LSD, de naturaleza indeterminada.